TOMOGRAFÍA COMPUTADA DE TÓRAX
HALLAZGOS: Tubo traqueal con extremo distal a 50 mm de la carina. Atelectasia del lóbulo inferior izquierdo, con contenido hipodenso en los bronquios segmentarios y subsegmentarios, con respecto a secreciones. En los lóbulos superiores se observa opacidades focales en vidrio esmerilado, no presentes en estudio previo. Derrame pleural bilateral leve. Vasos del mediastino permeables, sin cambios. Dilatación de la aurícula izquierda. Catéter yugular derecho, con extremo distal en vena cava superior. Resto sin cambios.
IMPRESIÓN: Atelectasia del lóbulo inferior izquierdo. Focos de vidrio esmerilado de lóbulos superiores, que pueden estar en contexto inflamatorio. Derrame pleural bilateral. Dilatación auricular izquierda. Resto sin cambios.